Tomografía computada de tórax
Hallazgos: Árbol tráqueo bronquial principal permeable. Múltiples nódulos pleurales a derecha, de aspecto neoplásico, asociado a moderado derrame. Nódulos pulmonares bilaterales, los de mayor tamaño miden 20 mm en LSD y 12 mm en LID. Foco periférico de consolidación en LID de 3 cm., podría corresponder a lesión primaria. Moderado enfisema, de predominio en lóbulos superiores asociado a fibrosis cortical de predominio basal. Atelectasia parcial del lóbulo medio. Bandas atelectásicas en ambos lóbulos superiores, de aspecto cicatricial. Leve derrame pericárdico. Adenopatías mediastínicas, de hasta 21mm a nivel subcarinal, e hiliares derechas de hasta 14mm. Cámaras cardiacas de tamaño normal. El tronco de la arteria pulmonar mide 23 mm. Placas ateromatosas cálcicas aórticas y de tronco supraaórticos. Calcificaciones coronarias. Esqueleto óseo sin alteraciones relevantes.
Impresión diagnóstica: Foco periférico de consolidación del LID, tumefacto, podría corresponder a lesión primaria. Múltiples nódulos pulmonares bilaterales y pleurales derechos, de aspecto neoplásico. Adenopatías mediastínicas e hiliares derechas. Leve derrame pericárdico. Enfisema asociado a fibrosis. Ateromatosis aórtica y coronaria.